Tomografía computada de tórax

Descripción de hallazgos:
Leve artefacto por movimiento respiratorio. Examen con buena opacificación de la arteria pulmonar y sus ramas. No se observan defectos de llene en el árbol de la arteria pulmonar compatibles con trombos. El tronco de la arteria pulmonar mide 23 mm de diámetro. Discreto aumento de tamaño de las cámaras cardiacas derechas. Relación VD-VI mayor a 1. Extensas calcificaciones en arterias coronarias. Ateromatosis aórtica y de troncos supraaórticos. No se observan linfonodos mediastínicos aumentados de tamaño. Superficies pleurales y pericardio sin alteraciones. Arbol tráqueo bronquial principal permeable. Pulmones sin imágenes de condensación. Nódulo calcificado de 6 mm. en el segmento superior del lóbulo inferior derecho, benigno. Nódulo sólido de 3 mm en el segmento ápico posterior del lóbulo superior izquierdo (imagen 100). Tiroides aumentada de tamaño, con algunos nódulos hipodensos a izquierda. Esqueleto torácico sin lesiones traumáticas ni destructivas. Acentuados cambios degenerativos en columna dorsal.

Impresión diagnóstica:
Examen sin evidencias de tromboembolismo pulmonar. Leve dilatación de cavidades cardiacas derechas. Ateromatosis aortocoronaria y de troncos supraaórticos. Bocio nodular.